Hallazgos: Vía aérea principal permeable. No se observa focos de condensación. Atelectasia completa casi del lóbulo inferior izquierdo y parcial del lóbulo superior, que han disminuido. Atelectasias subsegmentarias basales derechas. Leve derrame pleural izquierdo, con densidad líquida y discreto componente intracisural, que ha disminuido significativamente respecto al estudio previo. Se ha retirado el tubo de drenaje pleural. Pequeña burbuja aérea en el espesor del derrame. Derrame pleural laminar derecho, también de menor cuantía. Grandes vasos mediastínicos permeables y de calibre conservado, sin cambios. Corazón de tamaño normal. Leve cantidad de líquido pericárdico en el receso inferior, que también ha disminuido. Persisten las adenopatías cervicales inferiores izquierdas y otra en cadena mamaria interna derecha, sin cambios. Resto del estudio sin cambios.
Impresión diagnóstica: Leve derrame pleural izquierdo bilateral, que han disminuido respecto a estudio previo. Retiro del drenaje pleural. Adenopatías cervicales inferiores izquierdas y en cadena mamaria derecha sin cambios.